TC de tórax
Hallazgos: Defecto de partes blandas pre-esternales sin cambios significativos. Han disminuido los cambios inflamatorios adyacentes a reparación esternal. No se observan colecciones a este nivel. Esternotomía media con signos de consolidación parcial a nivel del manubrio. Alambres cerclaje continuos, sin cambios en su morfología. Electrodos pericardicos sin cambios. Árbol traqueo-bronquial principal permeable. Atelectasias subsegmentarias bibasales, sin cambios. Persisten nódulos sólidos bilaterales, estables en número, sin cambios respecto a estudio previo, salvo uno en el segmento apicoposterior del LSD (IM 38), mide 3.6 mm (anteriormente 3 mm). No se observa focos de condensación ni derrame pleural. Corazón sin cambios. Grandes vasos mediastínicos y supra-aórticos, sin variaciones. Tronco de la arteria pulmonar mide 29 mm, en límite normal-alto. No se observa linfonodos mediastínicos mayores de 10 mm ni derrame pleural. Esqueleto torácico sin lesiones de aspecto agresivo.
Impresión: Reparación de dehiscencia esternal con leve disminución de los cambios inflamatorios. No se observan colecciones. Nódulos pulmonares bilaterales, de naturaleza indeterminada. Se sugiere controlar. Resto sin cambios significativos.